HALLAZGOS:
Arbol traqueobronquial permeable, de calibre conservado. Vasos supra aórticos de configuración habitual. Aorta y arteria pulmonar de calibre conservado. No observo linfonodos mediastínicos aumentados de volumen. Pulmones bien expandidos. Nódulo calcificado de 3 mm. en el segmento apical del lóbulo superior derecho. No observo imágenes sugerentes de condensaciones. No observa derrame pleural ni neumotórax.

IMPRESIÓN DIAGNÓSTICA:
Nódulo pulmonar derecho calcificado de aspecto benigno.